INFORME DE TC DE TÓRAX
DESCRIPCIÓN DE HALLAZGOS: Vía aérea principal permeable. Atelectasia subsegmentaria en el lóbulo medio. No se identifica focos de condensación ni nódulos pulmonares mayores de 5 mm. Superficies pleurales y pericardio sin alteraciones. Corazón de tamaño normal. Grandes vasos mediastínicos de trayecto y calibre normales. No se observan linfonodos mediastínicos aumentados de tamaño. Engrosamiento parietal de aspecto inflamatorio del tercio proximal del esófago, asociada a cambios inflamatorios del tejido adiposo adyacente. No se identifican imágenes sugerentes de cuerpo extraño. Esqueleto torácico sin lesiones infiltrativas.
IMPRESIÓN: Engrosamiento parietal de aspecto inflamatorio tercio proximal del esófago, asociada a cambios inflamatorios del tejido adiposo circundante.